Hallazgos: Aorta torácica de calibre y trayecto conservados en todos sus segmentos, sin flaps de disección ni imágenes sugerentes de hematomas intramurales. Presenta placas ateromatosas calcificacadas en aorta y vasos supra-orticos. Tronco de la arteria pulmonar de 21 mm de diámetro. Grandes vasos mediastínicos de trayecto y calibre normales. Corazón de tamaño conservado. Calcificaciones coronarias. No se identifica dilatación de la arteria bronquiales. Adenopatía hiliar izquierda de 12 mm. No se identifica derrame pleural ni pericárdico. Árbol traqueo-bronquial principal permeable. En el segmento posterior del lóbulo superior derecho se observa una imagen de condensación irregular y retráctil, asociada a disminución de volumen y engrosamiento de los septos, la cual se observa marginada por vidrio esmerilado. Múltiples áreas de opacidad en vidrio esmerilado bilateral de predominio en lóbulos superiores donde se presenta una de distribución algo más central. Asocia extensas áreas de engrosamiento septal difuso de similar distribución. Imagen de condensación de morfología masiforme y bordes espiculados en el segmento basal posterior del lóbulo inferior izquierdo, que mide 34 x 30 mm en sus ejes axiales principales y determina aparente interrupción de las estructuras vasculares y bronquiales. También se reconocen numerosos nódulos pulmonares sólidos bilaterales de hasta 12 mm de distribución aleatoria, de bordes irregulares y otros espiculados, algunos de los cuales se marginan de vidrio esmerilado y asocian engrosamiento septal (ejemplo imágenes 127, 128, 168, 180, 181, 189, 209, 268, etc). No se identifican lesiones de aspecto agresivo evidentes en el esqueleto torácico.
Impresión: Masa pulmonar izquierda de aspecto neoplásico, posiblemente neoplasia pulmonar primaria. Existe un segundo foco de condensación en lóbulo superior derecho también de morfología sospechoso, pudiendo corresponder a una neoplasia pulmonar multifocal dado los hallazgos asociados. Las imágenes de opacidad en vidrio esmerilado, así como aquellas que marginan las lesiones principales y los múltiples nódulos, pudieran representar focos hemorrágicos o diseminación. Nódulos pulmonares bilaterales, sugerentes de compromiso secundario. Adenopatía hiliar derecha. Ateromatosis aortocoronaria y de vasos supraaórticos. Cambios degenerativos de la columna dorsal.